TC de tórax
Hallazgos: Aorta torácica permeable, aumentada de calibre, elongada, con placas de ateroma en el cayado aórtico y en la aorta descendente, sin imágenes de úlceras ni trombos. La aorta ascendente mide 38 mm y la aorta descendente 34 mm de diámetro. Árbol tráqueo-bronquial principal permeable. Pulmones adecuadamente insuflados. Nódulo de 4mm en el lóbulo medio. Nódulo de 8mm en el segmento lateral del lóbulo inferior derecho. Nódulo de 3 mm en el segmento apicoposterior del LSI No se observa derrame pleural. Algunos linfonodos mediastínicos de tamaño dentro de límites normales. Corazón de tamaño normal, sin trombos. Calcificaciones en arterias coronarias.
Impresión: Ateromatosis aórtica y de arterias coronarias. Nódulos pulmonares de carácter indeterminado, sin cambios al comparar con estudio previo.